HALLAZGOS: Vía aérea principal permeable. Leve engrosamiento septal apical derecho. Atelectasia casi completa del lóbulo inferior y subsegmentaria anterior del lóbulo superior a derecha. Atelectasias subsegmentarias izquierdas. No han aparecido focos de condensación. Ha aparecido severo derrame pleural derecho con realce de las hojas pleurales y bordes convexos, y laminar a izquierda. Mayor extensión y tamaño del engrosamiento pleural nodular bilateral, con compromiso predominante de las porciones costales y diafragmáticas; el de mayor tamaño a izquierda mide 30 x 9 mm (imagen 176). Corazón de tamaño normal. No se observa derrame pericárdico. Grandes vasos mediastínicos permeables, de calibre normal. Hipodensidad en la vena innominada, compatible con artefacto de flujo. Conglomerado adenopático paratraqueal inferior derecho y subcarinal de 30 mm, adenopatías periesofágicas inferiores de hasta 12 mm, retrocrural derecha de 9 mm y epipericárdicas bilaterales de hasta 10 mm; todas de mayor tamaño y la mayoría con centro hipodenso. También han aparecido adenopatías retrotraqueal de 13 mm y en ambas cadenas mamarias de hasta 10 mm. No han aparecido lesiones óseas de aspecto agresivo. Foco de enostosis en el cuerpo vertebral T5. Placa y tornillos de osteosíntesis claviculares izquierdos, sin cambios. Tiroides aumentada de tamaño en forma difusa, similar a estudio previo. Reservorio de quimioterapia en región pectoral izquierda con extremo distal en vena cava superior, sin cambios.
IMPRESIÓN: Significativa progresión del engrosamiento pleural metastásico bilateral, asociado a la aparición de severo derrame pleural derecho con signos de organización y laminar izquierdo. Progresión en tamaño y número de las adenopatías secundarias. Atelectasia pasiva casi completa del lóbulo inferior derecho y subsegmentarias bilaterales. Resto del estudio sin cambios significativos que consignar.